TC de tórax

Descripción de hallazgos:
Vía aérea principal permeable. Leve engrosamiento del intersticio axial bilateral. No se observa imágenes de condensación. Nódulo pulmonar de 7 mm en el segmento basal anteromedial del lóbulo inferior izquierdo. Nódulos pulmonares bilaterales de hasta 5 mm. No se observa derrame pleural ni neumotórax. Grandes vasos mediastínicos de trayecto y calibre conservados. Linfonodos mediastínicos menores de 10 mm. Pequeña hernia hiatal por deslizamiento. Catéter venoso yugular izquierdo con extremo en vena cava superior.

Impresión:
Nódulos pulmonares bilaterales de naturaleza indeterminada. Algunos signos de edema intersticial pulmonar.